TOMOGRAFÍA COMPUTADA DE TÓRAX
HALLAZGOS: Árbol traqueo-bronquial principal permeable. Pulmones sin imágenes de condensación ni nódulos sospechosos. Pequeños nódulos calcificados, en lóbulo superior derecho, apical izquierdo y lingular. Opacidad lineal atelectásica basal derecha. Pericardio sin alteraciones. No se observa derrame pleural. Corazón de tamaño normal. Grandes vasos mediastínicos de trayecto y calibre normales. No se observan linfonodos mediastínicos mayores de 10 mm. En cortes de abdomen se observan fracturas de las apófisis transversas derechas visibles. No se observan otras lesiones óseas traumáticas ni destructivas en el esqueleto torácico.
IMPRESIÓN: Tomografía computada de tórax sin hallazgos patológicos significativos. Fractura de las apófisis transversas lumbares derechas.